TC DE TÓRAX
DESCRIPCIÓN DE HALLAZGOS: Tráquea y bronquios principales permeables. Leve enfisema pulmonar de predominio paraseptal y en lóbulos superiores, bula apical derecha de 5 cm. Líneas de sutura en parénquima pulmonar en el vértice derecho y segmento superior del lóbulo inferior derecho. A este nivel el nódulo de 7 mm que se veía en el examen previo ya no es visible. En el presente control sólo se visualiza un nódulo poligonal de 5 mm del segmento medial del lóbulo medio, que en retrospectiva ya estaba presente en el estudio precedente, y no ha variado. No se observa nuevos nódulos pulmonares. Aorta y arteria pulmonar de calibre normal. Corazón de tamaño conservado. No hay derrames pleural ni pericárdico. No se observa lesiones óseas.
IMPRESIÓN: Nódulo pulmonar del lóbulo medio, de aspecto benigno pues se encuentra estable en tamaño con respecto a estudio del año 2009. No se observa aparición de nuevos nódulos pulmonares. Enfisema pulmonar leve, bula apical derecha.